Informe de TC de tórax

Hallazgos:
Arbol tráqueo bronquial principal permeable. Derrame pleural más que moderado bilateral, a izquierda acompañado de pequeña atelectasia pasiva bibasales. Engrosamiento difuso y simetico de los septos interlobulillares y cisuras. Se observa además dos nódulos calcificados en el lóbulo superior derecho y en el lóbulo inferior derecho, el mayor de 3 mm., ambos en situación subpleural, de carácter benigno. Se observa múltiples linfonodos paratraqueales bilaterales sub-aórticos, y paratraqueales superiores, el mayor de 7 mm. corazón de tamaño normal. grandes vasos mediastínicos de trayecto y calibre normal. ateromatosis calcificada de arterias, aorta y coronarias. Cambios degenerativos de columna dorsal. Sonda enteral avanzada hasta tercio distal del esófago.

Impresión:
Los engrosamiento septales y cisurales según lo descrito podrían corresponder a edema, si bien no se puede descartar linfangitis. Derrame pleural bilateral mayor a izquierda con atelectasias pasivas. Ateromatosis aorto-coronaria.